Tomografía computada de tórax

Hallazgos:
Tubo orotraqueal a 2,7 cm de la carina. Engrosamiento peribronquial difuso. Focos de densidad en vidrio esmerilado difusos, de distribución predominante peribroncovascular, con otros de nodulares centrolobulillares confluentes. Se asocia a focos de condensación y signos de bronquiolitis en ambos lóbulos inferiores, en la língula y en el lóbulo superior izquierdo. No hay evidencia de engrosamiento septal ni de cisuras. No se observa derrame pleural ni pericárdico. Corazón de tamaño normal. Grandes vasos mediastínicos de calibre normal. No se observan linfonodos mediastínicos mayores de 10 mm.

Impresión diagnóstica:
Focos de condensaciones y en vidrio esmerilado multifocales, asociado a bronquiolitis, probablemente en contexto inflamatorio-infeccioso.